TC de tórax

Hallazgos:
Examen técnicamente adecuado, con buena opacificación de la arteria pulmonar y sus ramas. No se observa defectos de llene en el árbol arterial pulmonar compatibles con trombos. Tronco de la arteria pulmonar mide 31 mm de diámetro, sin cambios. Cámaras cardiacas de tamaño conservado, con relación VD/VI < 1. Ateromatosis coronaria. Grandes vasos mediastínicos de trayecto y calibre habitual. Ateromatosis calcificada de vasos supraaórticos y de la aorta. Catéter venoso subclavio izquierdo con extremo distal en vena cava superior. Adenopatía subaórtica e hiliares bilaterales de hasta 12 mm, de mayor tamaño. Leve derrame pericárdico, con bolsillo supradiafragmático, sin cambios. Derrame pleural laminar bilateral. Leve mayor extensión del compromiso parenquimatoso multifocal bilateral, el que presenta marcado aumento de densidad de los focos de vidrio esmerilado con engrosamiento septal con aspecto “en empedrado”, y que en gran parte ha sido reemplazado por focos de condensación predominantemente periféricos en lóbulos superiores y peribroncovasculares en los inferiores. Persiste leve dilatación de bronquial asociada. Esqueleto torácico sin lesiones de aspecto agresivo. Colecistolitiasis y contenido denso vesicular, sin cambios.

Impresión:
Examen sin evidencia de tromboembolismo pulmonar. Moderada progresión del compromiso parenquimatoso pulmonar global, con significativo aumento de los focos de condensación y persistencia de los signos de organización. Adenopatías hiliares y mediastínicas, de aspecto reactivo. Leve dilatación del tronco de la arteria pulmonar, sin cambios. Leve derrame pericárdico, de similar cuantía. Resto del estudio sin variaciones significativas.